Tomografía computada de tórax
Hallazgos: Traquea y bronquios principales permeables. Se logra adecuada opacificación de la arteria pulmonar, la cual es de calibre normal a nivel de su tronco principal, no se observa defectos de llene endoluminales sugerentes de trombos. Ascenso del hemidiafragma derecho. Pulmones regularmente insuflados. Condensaciones atelectásicas bibasales. Opacidades en vidrio esmerilado en el segmento língular. Moderado derrame pleural, de mayor cuantía a derecha. No hay evidencia de neumotórax. Linfonodos mediastínicos de tamaño dentro de límites normales Corazón de tamaño en límite superior, sin signos de derrame pericárdico. Calcificaciones parietales aórticas. Vía venosa yugular derecha con su extremo distal a nivel de la vena cava superior.
Impresión: Examen negativo para tromboembolismo pulmonar Moderado derrame pleural bilateral, asociado a condensaciones atelectásicas en los lóbulos inferiores. Opacidad en vidrio esmerilado en al língula, inespecífico.